TC de tórax
Descripción de hallazgos: Tráquea y árbol bronquial principal permeables. No se observa focos de consolidación. Se observa un nódulo de 2 mm en el segmento anterior del lóbulo superior derecho y una imagen lineal de 2 mm. sugerente de impactación mucosa, y nódulo de 3 mm subpleural en el segmento basal lateral izquierdo, sin cambios. Enfisema paraseptal aislado de 6 mm en el lóbulo inferior derecho, sin cambios. No se observa derrame pleural. Grandes vasos mediastínicos de trayecto y calibre normales. No se observa linfonodos mediastínicos aumentados de tamaño. Corazón de tamaño normal.
Impresión: Nódulos pulmonares estables, de aspecto benigno.